TC de tórax

Hallazgos:
Tubo endotraqueal en posición adecuada. Catéter yugular con su extremo distal en vena cava superior. Extenso derrame pleural bilateral. No se observa neumotórax. Condensación periférica compatible con atelectasia pasiva en lóbulos inferiores. En el lóbulo inferior derecho se observa un compromiso mas extenso de condensaciones parcheadas asociadas a áreas de atenuación de esmerilado Cardiomegalia leve. Extensa calcificaciones en territorio de arterias coronaria. Puentes coronarios. Aorta de trayecto y calibre normales con extensa placas calcificadas en su pared. Dilatación del tronco de la arteria pulmonar (36 mm).

Impresión:
Sin evidencia de neumotórax. Derrame pleural bilateral extenso con fenómeno atelectasia pasiva en lóbulos inferiores. Extenso foco de condensación parcheada del lóbulo inferior derecho, posiblemente neumónico.